TC de tórax

Hallazgos:
En el territorio vascular pulmonar no se observa defectos de llene que sugieran tromboembolismo. El tronco de la arteria pulmonar principal mide 29 mm. Corazón de tamaño normal. Leve cantidad de líquido pericárdico. Aorta torácica de calibre conservado, con placas de ateroma principalmente distribuidas en el cayado aórtico y aorta descendente. Arterioesclerosis de tronco supraaórticos. Leve dilatación del origen de la arteria subclavia izquierda donde alcanza un diámetro de hasta 2.2 cm. Traquea y bronquios permeables, de calibre conservado. Secreciones bronquiales. Enfisema pulmonar centro-lobulillar de predominio en los lóbulos superiores. Ha aparecido opacidad en vidrio esmerilado bilateral que predominan en las regiones medias y superiores de ambos pulmones. No se observan focos de condensación. Leve derrame pleural bilateral.

Impresión diagnóstica:
Examen negativo para tromboembolismo pulmonar. Enfisema pulmonar. Opacidad en vidrio esmerilado bilateral que pueden corresponder a edema o sangramiento pulmonar, con mayor probabilidad. Leve derrame pleural bilateral. Arterioesclerosis aórtica y coronaria.